TC de tórax
Hallazgos: Aorta torácica de calibre y trayecto conservados en todos sus segmentos. Presenta placas ateromatosas, algunas de ellas calcificadas, más evidentes en el arco aórtico Tronco de la arteria pulmonar de 28 mm de diámetro. Corazón de tamaño normal. Relación VD/VI <1. Leve derrame pericárdico y algunas calcificaciones en arterias coronarias. Adenopatía paratraqueal derecha de 10 mm. El resto de los linfonodos mediastínicos son de tamaño normal. Árbol traqueo-bronquial principal permeable. Algunas secreciones mucosas en bronquio derecho. Pulmones adecuadamente insuflados, sin imágenes de condensación. Pequeños nódulos, algunos parcialmente sólidos y otros en vidrio esmerilado, en el LSD que van de los 4 a los 6 mm (Imágenes 111, 115, 117, 119) de naturaleza indeterminada. Bandas atelectásicas bibasales. No se observa derrame pleural ni neumotórax. Esqueleto torácico con cambios degenerativos multisegmentarios
Impresión diagnóstica: Sin evidencia de síndrome aórtico agudo. Leve derrame pericárdico. Ateromatosis aórtica. Pequeños nódulos pulmonares de naturaleza indeterminada.